Descripción de hallazgos:
Pulmones adecuadamente insuflados, sin imágenes de condensación ni nódulos sospechosos mayores de 5 mm. Atelectasias subsegmentarias bibasales del lóbulo medio y língula. Superficies pleurales y pericardio sin alteraciones. Corazón de tamaño normal. Grandes vasos mediastínicos de trayecto y calibre normales. No se observan linfonodos mediastínicos mayores a 10 mm de diámetro en su eje menor. Esqueleto torácico sin lesiones traumáticas ni infiltrativas evidentes.

Impresión:
Pequeñas bandas atelectásicas subsegmentarias bibasales del lóbulo medio y língula.